Descripción de hallazgos: Árbol tráqueo bronquial principal permeable. No se observa focos de condensación. Atelectasia completa del lóbulo inferior izquierdo y de gran parte de la língula. Atelectasias subsegmentarias en el lóbulo medio y en los segmentos basales posteriores del lóbulo inferior derecho asociado a vidrio esmerilado parchado, principalmente en la base. Derrame pleural bilateral leve a derecha y severo a izquierda, sin engrosamientos pleurales ni signos de loculación. Nódulo sólido de 4 mm en el segmento medial del lóbulo medio (imagen 120), otro nódulo de 3 mm en el segmento lateral del lóbulo medio (imagen 144), otros pequeños nódulos menores a 3 mm, algunos calcificados (imagen 156-47) Pericardio sin alteraciones. Corazón de tamaño normal. Grandes vasos mediastínicos de calibre y trayecto conservados. Ateromatosis aórtica. Linfonodos pectorales izquierdos levemente aumentados de tamaño hasta 8 mm. Linfonodos paracardíaco derecho de 10 mm, hiliares derechos de hasta 13 mm y cervical inferior izquierdo de 11 mm. Esqueleto torácico sin lesiones infiltrativas. Imagen hipodensa en el lóbulo tiroídeo derecho de 6 mm. En la mama izquierda se identifica una calcificación de 4 mm. Área esclerótica en el aspecto anterolateral izquierdo del tercer cuerpo vertebral dorsal.
Impresión diagnóstica: Derrame pleural bilateral severo a izquierdo y leve a derecha. Atelectasia completa del lóbulo inferior izquierdo y parcial de la língula. Pequeños nódulos pulmonares de naturaleza indeterminada. Adenopatías hiliares derechas, paracardíaca derecha, cervical inferior y retropectorales izquierdas. Foco esclerótico en cuerpo vertebral dorsal, que puede ser de origen secundario.